Informe de TC de tórax

Hallazgos:
Vía aérea principal permeable. Algunos tapones mucosos subsegmentarios. Discreta pérdida de la morfología de la tráquea superior, sin identificar engrosamientos ni nódulos adyacentes, con secreciones traqueales distales. Nódulos pulmonares bilaterales han aumentado de tamaño, a modo de ejemplo el del segmento superior del LID mide 7 mm (antes 3 mm; imagen 172) y lingular inferior mide 8 mm (antes 4 mm; imagen 224). Han aparecido nuevos nódulos apical del LSD (mide 3 mm; imagen 64), basal lateral del LID de 3 y 6 mm (imagen 218), medial del LM de 7 mm (imagen 209) y lingular inferior de 6 mm (imagen 236). Ya no es evidente el nódulo del segmento basal medial del LID. Opacidades en vidrio esmerilado y focos de relleno alveolar en el lóbulo inferior izquierdo, predominantemente en los segmentos basales, y algunos nódulos centrolobulillares en lóbulo inferior derecho. No se observa derrame pleural ni pericárdico. Grandes vasos mediastínicos de calibre normal, permeables. Elongación de vasos supraaórticos. Ateromatosis aórtica y supraaórtica. Corazón de tamaño normal. Calcificaciones coronarias y en el plano valvular aórtico. No se identifican linfonodos aumentados de tamaño. Tiroides aumentada de tamaño, de menor magnitud. Nódulos tiroideos bilaterales, de mayor tamaño a derecha con calcificación excéntrica de 8 mm. Hígado de contorno algo nodular con lesiones hipodensas de hasta 12 mm. Nódulo suprarrenal izquierdo de 14 x 8 mm. Riñón izquierdo de forma y tamaño normales, con quistes simples de hasta 20 mm y adelgazamientos corticales focales. Suprarrenal y riñón derechos no visualizados. Divertículos colónicos no complicados. No se observan lesiones óseas de aspecto agresivo. Fracturas costales derechas antiguas, sin cambios.

Impresión:
Progresión en número y tamaño de los nódulos pulmonares bilaterales metastásicos. Focos de vidrio esmerilado y relleno alveolar de predominio en LII, de aspecto inflamatorio - infeccioso. Ateromatosis aortocoronaria. Degeneración esclerótica valvular aórtica. Nódulos tiroideos bilaterales. Nódulo suprarrenal izquierdo de naturaleza indeterminada. Lesiones focales hepáticas de aspecto quístico. Quistes y cicatrices renales izquierdas.